TC de tórax

Hallazgos:
Árbol traqueo-bronquial principal permeable. Atelectasias subsegmentarias bibasales. Moderado derrame pleural bilateral. Corazón aumentado de tamaño. Aorta ascendente mide 38 mm y la descendente 30. El tronco de la arteria pulmonar mide 31 mm, con placas ateromatosas calcificadas. Pericardio sin alteraciones. Múltiples adenopatías supraclaviculares, mediastínicas, hiliares bilaterales, axilares y mamarias, las mayores miden hasta 25 mm. Esqueleto torácico sin lesiones.

Impresión:
Múltiples adenopatías supraclaviculares, mediastínicas, hiliares bilaterales, axilares y mamarias, considerar una enfermedad linfoproliferativa. Atelectasias subsegmentarias bibasales. Moderado derrame pleural bilateral. Cardiomegalia. Ateromatosis aórtica